TC de tórax
Descripción de hallazgos: Se cuenta con examen previo de Noviembre del 2011, para comparar. Árbol tráqueo bronquial principal permeable. Corazón de tamaño normal. No se identifica derrame pericárdico. Aorta y ramas supra aórticas principales de calibre conservado. Linfonodos mediastínicos menores de 10 mm. En el parénquima pulmonar se identifica opacidades reticulares y vidrio esmerilado periférico, bronquiolectasias por tracción, distribuidas en forma difusa, sin un claro gradiente ápico basal y sin imágenes de panalización, algo más acentuado respecto a examen previo disponible. Áreas de enfisema centroacinar y para septal apical bilateral, de similar cuantía respecto a estudio previo. No observo focos de condensación. No observo derrame pleural ni neumotórax.
Impresión diagnóstica: Signos de enfermedad intersticial difusa, de tipo fibrótico, sin patrón UIP, con signos de leve progresión respecto a estudio previo disponible. Enfisema pulmonar bilateral, sin cambios significativos respecto a estudio previo.